TC DE TÓRAX

DESCRIPCIÓN DE HALLAZGOS:
Árbol traqueo bronquial principal permeable con calcificaciones en su pared. Dos nódulos sólidos en relación a bandas atelectásicas subsegmentarias del lóbulo inferior izquierdo, levemente disminuidos de tamaño, de 5 a 4 mm. Persiste nódulo en el segmento basal lateral de lóbulo inferior izquierdo, mide 4 mm, sin cambios significativos (imagen 106). No se observan otros nódulos. Vasos mediastínicos principales de calibre y trayecto normal. Ateromatosis cálcica aórtica y de troncos supraaórticos. Corazón de tamaño normal. Calcificaciones coronarias y de los planos valvulares aórtico y mitral. Superficies pleurales y pericardio sin alteraciones. No se observa linfonodos mediastínicos aumentados de tamaño. Catéter de reservorio con su extremo distal en vena cava superior. No se observa lesiones óseas traumáticas ni destructivas.

IMPRESIÓN:
Nódulos pulmonares izquierdos sin cambiossignificativos. Ateromatosis aortocoronaria.